TC de tórax
Hallazgos: Árbol tráqueo-bronquial principal permeable. Pulmones bien insuflados, sin imágenes de condensación ni nódulos. No se observa derrame pleural ni neumotórax. Grandes vasos mediastínicos de trayecto y calibre normal. No se observa linfonodos mediastínicos aumentados de tamaño. Corazón de tamaño normal. Nódulo suprarrenal derecho de 24 mm como hallazgo incidental que podría corresponder a un adenoma.
Impresión: No se observan nódulos pulmonares en este estudio. Nódulo suprarrenal derecho como hallazgo incidental.